TC DE TÓRAX
HALLAZGOS: Traquea y bronquios principales permeables. Persiste el engrosamiento difuso de las paredes bronquiales y algunos bronquios segmentarios y subsegmentarios en lóbulo superior e inferior izquierdo, con ocupación por secreciones y algunas bronquiectasias cilíndricas bilaterales, sin cambios respecto a estudio previo. Se han mantenido las opacidades nodulares centrolobulillares bilaterales, algunas con morfología en árbol en brote, sin cambios significativos. No han aparecido focos de condensación ni nódulos sospechosos. Derrame pleural izquierdo, de leve mayor cuantía que en examen anterior. Corazón de tamaño normal. Pericardio sin lesiones. Grandes vasos mediastínicos de trayecto y calibre normales. Placa ateromatosas calcificadas aórticas y de vasos supraaórticos. No se observan linfonodos mediastínicos aumentados de tamaño. Nódulo hipodenso tiroideo derecho de 9 mm. Pequeña hernia hiatal.
IMPRESIÓN DIAGNÓSTICA: Enfermedad difusa de la vía aérea, con bronquiectasias y signos inflamatorios bronquiales, sin cambios significativos. Derrame pleural izquierdo. Ateromatosis aórtica.